Tomografía computada de tórax

Hallazgos:
Vía aérea principal permeable. Opacidades nodulares, algunas confluentes, en los lóbulos superiores y medio, focos de condensación y opacidades en vidrio esmerilado en la língula y en los lóbulos inferiores. Presentan distribución predominante peribroncovascular y la mayor mide 25 mm (língula, imagen 177), con una pequeña excavación de 5 mm. Esta última no estaba presente en una tomografía anterior de septiembre. Leve derrame pleural bilateral, no loculado. Atelectasia parcial de los lóbulos inferiores y bandas atelectásicas bibasales. Corazón de tamaño normal. No se observa derrame pericárdico. Aorta y arteria pulmonar permeables, de calibre normal. Estenosis de la vena yugular interna izquierda en su aspecto distal. Adenopatías cervicales inferiores izquierdas de hasta 22 mm. No se observan linfonodos mediastínicos, hiliares ni axilares mayores de 10 mm. No se observan lesiones óseas de aspecto agresivo. Fracturas antiguas costales superiores izquierdas e inferiores derechas. Tiroides levemente aumentada tamaño. Catéteres yugular y epicutáneo izquierdos, ambos con sus extremos distales en vena cava superior. Linfonodos axilares menores de 10 mm. Bazo parcialmente visualizado, impresiona de mayor tamaño. Presenta focos de hiperrealce de hasta 6 mm con respecto de hamartomas, y áreas hipodensas periféricas cuneiformes. Resolución del neumoperitoneo. Edema del tejido celular subcutáneo de la pared toracoabdominal, sin colecciones.

Impresión:
Focos de ocupación bilateral del espacio aéreo, que impresionan en contexto infeccioso. Leve derrame pleural bilateral loculado y atelectasia pasiva. Disminución de calibre de la vena yugular, secundario a trombosis venosa crónica. Adenopatías cervicales inferiores izquierdas. Esplenomegalia de mayor magnitud. Focos de isquemia-infartos esplénicos. Ascitis leve, sin cambios.